INFORME DE TC DE TÓRAX
HALLAZGOS: Árbol traqueo-bronquial principal permeable. Escasas bronquiectasias cilíndricas en lóbulos inferiores. Atelectasia subsegmentaria basal posterior izquierda. Pulmones sin imágenes de condensación. Algunos pequeños nódulos pulmonares bilaterales calcificados, benignos. No se observa otros nódulos. Superficies pleurales y pericardio sin alteraciones. Corazón levemente aumentado de tamaño a expensas de aurícula izquierda. Grandes vasos mediastínicos de calibre normal. Aorta y troncos supraaórticos levemente elongados, con calcificaciones parietales. Ateromatosis coronaria. Calcificaciones en el anillo valvular mitral. No se observan linfonodos mediastínicos aumentados de tamaño. Linfonodo hiliar pulmonar izquierdo de 9 mm, inespecífico. Esqueleto torácico sin lesiones destructivas ni infiltrativas evidentes.
IMPRESIÓN: Examen sin evidencia de diseminación torácica. Leve cardiomegalia. Ateromatosis calcificada aortocoronaria y de tronco supraaórticos.